TC de tórax

Hallazgos:
Tráquea y bronquios principales permeables. No se observa focos de condensación pulmonar. Atelectasias subsegmentarias basales derechas y de la língula. No se reconocen nódulos sospechosos. Nódulo calcificado a 6 mm apical derecho, benigno. Tenues focos de vidrio esmerilado en lóbulos superiores y inferiores, algunos de distribución centrolobulillar. Leve derrame pleural a derecha. Líquido pleural laminar a izquierda. Corazón de tamaño normal, con dilatación, hipodensidad y adelgazamiento apical del VI. Mínimo derrame pericárdico. Stent en la arteria DA proximal y calcificaciones en arterias coronarias. Dispositivo marcapasos subclavio izquierdo, con electrodos en aurícula y ventrículo derechos. No hay representación de la vena yugular interna ni braquiocefálica izquierdas. Restantes vasos mediastínicos de calibre y trayecto normales. Ateromatosis aórtica, coronaria y de vasos supraaórticos con irregularidad de la superficie de las placas en la aorta descendente.. No se identifica linfonodos mediastínicos ni hiliares aumentadas de tamaño. No se observa lesiones óseas de aspecto agresivo. Secuelas de fracturas costales bilaterales.

Impresión:
Examen sin evidencias de diseminación torácica. Pequeñas áreas de vidrio esmerilado bilaterales, de aspecto inflamatorio. Leve derrame pleural y pericárdico. Secuela infarto apical del VI. Ateromatosis aortocoronaria.